TOMOGRAFÍA COMPUTADA DE TÓRAX
HALLAZGOS: Tráquea y bronquios principales permeables, signos de lobectomía inferior izquierda. Parénquima pulmonar muestra compromiso difuso caracterizado por opacidades reticulares de distribución periférica preferente de la base a ambos lóbulos inferiores y asociadas a bronquiectasias y bronquioloectasias por tracción. No observo nódulos ni masas pulmonares. Espacio post neumonectomía inferior izquierdo ocupado por moderada cantidad de líquido, con realce de sus paredes, sin evidencias de masa a este nivel. Se observan dos adenopatías prevasculares, una por delante del tronco de la arteria pulmonar y otra a nivel del arco aórtico, ambas de 11 mm de diámetro menor, con pérdida del hilio adiposo. Aorta y arteria pulmonar permeables, el tronco de la arteria pulmonar mide 3 cm. Corazón de tamaño normal, no hay derrame ni engrosamiento en el pericardio. Múltiples fracturas costales a izquierda. Glándulas suprarrenales sin alteraciones. Nódulo pulmonar periférico basal derecho, calcificado.
IMPRESIÓN: Control de Ca pulmonar, adenopatías regionales que se sugiere comparar con exámenes previos. Fracturas costales a izquierda. Enfermedad pulmonar difusa, con elementos de fibrosis. Granuloma calcificado basal derecho.